Tomografía computada de tórax
Descripción de hallazgos: Examen técnicamente limitado por artefacto de movimiento respiratorio. Árbol traqueo-bronquial principal permeable. Leve neumotórax derecho con tubo de pleurostomía en 7° espacio intercostal ipsilateral y extremo a en el espacio pleural adyacente a la región basal y medial del lóbulo medio. Enfisema de partes blandas adyacente al tubo. Vidrio esmerilado y pequeñas condensaciones parchadas en LSD, LM y LID de distribución peribroncovascular. Leve derrame pleural derecho, con atelectasia pasiva de segmentos posteriores del LID. Corazón de tamaño normal. Calcificaciones coronarias y en el anillo mitral. Leve cantidad de líquido pericárdico. Placas parietales calcificadas en aorta y vasos supra-aórticos. Aorta y arteria pulmonar de calibre normal. No se observa adenopatías mediastínicas. Imagen lítica de 8 x 8 x 8 mm en el cuerpo de T9, de aspecto no agresivo. Cambios degenerativos multisegmentarios en columna vertebral. Neumoperitoneo. Tiroides heterogénea.
Impresión diagnóstica: Neumotórax derecho leve. Vidrio esmerilado y condensaciones parchadas en pulmón derecho, posiblemente en contexto de re-expansión pulmonar. Derrame pleural derecho leve. Ateromatosis cálcica aorto-coronaria y de vasos supra-aórticos.